Informe de TC de tórax
Descripción de hallazgos: Examen técnicamente adecuado, con buena opacificación de la arteria pulmonar y sus ramas. No se observan defectos de llene en el árbol arterial pulmonar compatibles con trombos. Tronco de la arteria pulmonar de 29 mm de diámetro. Relación VD/VI < 1. Ambos valores en rango normal. Grandes vasos mediastínicos sin alteraciones. No se observan linfonodos mediastínicos aumentados de tamaño. Corazón de tamaño normal. Superficies pleurales y pericardio sin alteraciones. Árbol traqueo-bronquial principal permeable. Atelectasias pasivas bilaterales, con componentes lineales a izquierda. Opacidad mal definida basal posterior izquierda, que puede corresponder a un foco de neumonia. Pequeño foco de enfisema apical derecho. Discreto engrosamiento pleural de aspecto inespecífico en el aspecto posterior del lóbulo superior izquierdo. Esqueleto torácico sin lesiones.
Impresión: Examen sin evidencias de tromboembolismo pulmonar. Opacidad mal definida basal posterior izquierda, que puede corresponder a un foco de neumonia. Atelectasias bibasales de predominio a izquierda. Pequeño foco de enfisema apical derecho. Discreto engrosamiento pleural de aspecto inespecífico en el aspecto posterior del lóbulo superior izquierdo.